Antecedentes: Ca Ovario en quimioterapia. Se dispone de estudios previos, último del 28-04-20 para comparar. Hallazgos Árbol traqueo-bronquial principal permeable. Persisten tenues opacidades centrolobulillares agrupadas en vidrio esmerilado en el segmento basal posterior del LII. Pequeño nódulo sólido de 3 mm en el segmento apical del LSD (imagen 41), sin cambios desde 2011, por lo que se considera comportamiento benigno. No se observan otros nódulos. No se identifican focos de condensación, derrame pleural ni neumotórax. Corazón de tamaño normal. No se observa derrame pericárdico. Grandes vasos mediastínicos de calibre y trayecto normales. Ateromatosis cálcica del arco aórtico. No se identifican linfonodos hiliares ni mediastínicos aumentados de tamaño. No se observan lesiones óseas de aspecto agresivo. Reservorio de quimioterapia en región pectoral izquierda, con extremo distal del catéter en vena cava superior.
Impresión diagnóstica: Tenues densidades en vidrio esmerilado en el lóbulo inferior izquierdo, que no han variado. Ateromatosis aórtica.